Tomografía computada de tórax

Hallazgos:
Árbol traqueo-bronquial principal permeable. Pulmones adecuadamente insuflados, sin imágenes de condensación. Persiste pequeño nódulo en el lóbulo superior derecho sin cambios. No se observan nódulos sospechosos. Bandas atelectásicas subsegmentarias de la base del lóbulo medio e inferior izquierdo. Superficies pleurales y pericardio sin alteraciones. Corazón de tamaño normal. Grandes vasos mediastínicos de trayecto y calibre normales. Arco aortica con calcificaciones en su pared. No se observan linfonodos mediastínicos aumentados de tamaño. Bocio nodular tiroideo Pequeña hernia hiatal. Osteocondrosis dorsal baja. Esqueleto torácico sin lesiones traumáticas ni destructivas.

Impresión diagnóstica:
Pequeño nódulo pulmonar derecho sin cambios. Ateromatosis calcificada del arco aórtico. Bocio nodular tiroideo. Pequeña hernia hiatal.